TC de tórax
Hallazgos: Examen técnicamente limitado por artefacto de movimiento del paciente, en este contexto: Árbol tráqueo-bronquial principal permeable. Grandes vasos mediastínicos de trayecto y calibre normal. Pulmones hipoinsuflados, sin imágenes de condensación ni nódulos. Enfisema paraseptal y centroacinar. Derrame pleural bilateral leve asociado a fenómenos atelectasicos bibasales. Algunos septos interlobulillares engrosados en las bases ¿congestion pulmonar? No se observa linfonodos mediastínicos aumentados de tamaño. Corazón aumentado de tamaño. Calcificaciones parietal aorta y coronaries.
Impresión: Enfisema paraseptal y centroacinar. Derrame pleural bilateral leve asociado a signos sugerentes de edema intersticial en las bases pulmonares. .